Informe de TC de tórax

Hallazgos:
Examen técnicamente limitado por artefacto de movimiento y escaso contraste en ramas subsegmentarias pulmonares No se observan defectos de llene en el árbol arterial pulmonar principal, compatibles con trombos. Tronco de la arteria pulmonar de 26 mm de diámetro. Cámaras cardiacas de tamaño conservado, con relación VD/VI < 1. Grandes vasos mediastínicos de calibre normal, con vasos supraaórticos elogados de trayecto algo tortuoso. Ateromatosis aortica calcificada. Aorta torácica de calibre normal, sin imágenes sugerentes de disección. No se observan linfonodos mediastínicos aumentados de tamaño. Superficies pleurales y pericardio sin alteraciones. Árbol traqueo-bronquial principal permeable. Atelectasias bibasales subsegmentarias. No se observan focos de condensación ni nódulos mayores de 4 mm. Esqueleto torácico sin lesiones traumáticas ni infiltrativas evidentes.

Impresión diagnóstica:
Examen sin signos de Sd. aórtico agudo ni tromboembolismo pulmonar en sus ramas principales. Atelectasias bibasales subsegmentarias. Ateromatosis aortica calcificada